Tomografía computada de tórax

Hallazgos:
Tráquea y bronquios principales permeables. En el parénquima pulmonar se demuestra compromiso difuso caracterizado fundamentalmente por opacidades en vidrio esmerilado de distribución preferentemente periférica y mayor hacia las bases pulmonares, asociado a imágenes quísticas. No se observa panalización. Moderado enfisema de distribución preferente centrolobulillar, y hacia los lóbulos superiores. No observo masas pulmonares. Opacidad en banda, retráctil en segmento ápico posterior del lóbulo superior izquierdo de aspecto cicatricial. En el mediastino se observa linfonodos aumentados de tamaño de hasta 10 mm, no confluentes y con hilio adiposo conservado en ubicación paratraqueal inferior y a nivel de la ventana aorto pulmonar. Aorta torácica de calibre normal. Extensas placas ateromatosas calcificadas parietales. Arteria pulmonar de calibre normal. Corazón de tamaño normal, no observo alteraciones peri cárdicas. Los cortes incluyen abdomen, llama la atención la presencia de un gran quiste renal izquierda, de 9 cm, y de una imagen hiperdensa cortical, de 16 mm, ya descrito en informe de tomografía computada de abdomen previa disponible.

Impresión diagnóstica:
Los hallazgos descritos a nivel del parénquima pulmonar plantean como primera posibilidad diagnóstica una neumonía descamativa, dado el antecedente tabáquico. Enfisema pulmonar. Ateromatosis calcificada aórtica. Quistes renales a izquierda.